TC de tórax

Descripción de hallazgos:
Aorta de trayecto y calibre conservado. Aorta ascendente mide 27 mm y aorta descendente 20 mm. No se observan imágenes de aneurismas, disección ni hematomas intramurales. En cortes abdominales se observa disección del tronco celiaco con extensión a arteria hepática, común, propia y rama derecha e izquierda y una pequeña disección de la arteria de la arteria mesentérica superior. Segmentos visibles de las arterias carótidas comunes, vertebral y subclavia sin alteraciones. El tronco de la arteria pulmonar mide 21 mm, no se observan defectos de llene endovasculares sugerentes de trombos. Corazón de tamaño normal. Stent en la arteria coronaria descendente anterior. No se observan linfonodos mediastínicos aumentados de tamaño. Superficies pleurales y pericardio sin alteraciones. Árbol traqueo bronquial principal permeable. No se observan imágenes de condensaciones. Pequeño nódulo sólido de 3.5 mm en el segmento anterior del lóbulo superior derecho (imagen 75). Nódulo en la cisura menor derecha de 4 mm (imagen 106), otro nódulo sólido de 4 mm en el segmento lateral del lóbulo medio (imagen 116), dos nódulos en el lóbulo inferior derecho de hasta 4 mm, uno en el segmento basal lateral (imagen 129), y el otro en el segmento basal anterior (imagen 146), y un pequeño nódulo de 3 mm en el segmento basal lateral del lóbulo inferior izquierdo (imagen 179). Esqueleto torácico sin alteraciones.

Impresión diagnóstica:
Examen negativo para síndrome aórtico agudo torácico. Disección de tronco celiaco con extensión a arteria hepática común propia y rama derecha izquierda y pequeña disección de arteria mesentérica superior. Pequeños nódulos pulmonares de origen indeterminado.